Hallazgos: Tráquea y bronquios fuentes permeables. Algunas bronquiectasias cilíndricas en la língula y lóbulos inferiores, impactaciones mucosas en la vía distal. Atelectasia completa del lóbulo inferior izquierdo, con contenido hipodenso en el segmento proximal del bronquio lobar. Densidades nodulares centrolobulillares en vidrio esmerilado en el segmento anterior del lóbulo superior derecho, también, en menor medida en el segmento posterior de dicho lóbulo y en el pulmón izquierdo. Otros pequeños nódulos centrolobulillares en el lóbulo medio y lóbulo inferior derecho, algunos con morfología en "árbol en brote", asociadas a pequeños focos de relleno alveolar periféricos. Leve enfisema pulmonar centrolobulillar. No se observa derrame pleural. Aumento de tamaño de la glándula tiroides, con un gran nódulo en el lóbulo derecho de aproximadamente 6,6 cm, que se extiende al mediastino superior y determina desplazamiento y disminución de calibre de la tráquea. Grandes vasos mediastínicos permeables, con aumento de calibre del tronco de la arteria pulmonar, mide 32 mm. Corazón de tamaño normal. Calcificaciones en el trayecto de las arterias coronarias, no se observa derrame pericárdico. No se observa lesiones óseas de carácter destructivo. Linfonodos mediastínicos menores de 10 mm. Calcificación puntiforme mamaria izquierda, inespecífica.
Impresión diagnóstica: Hallazgos sugerentes de bronquiolitis infecciosa bilateral. Atelectasia lobar inferior izquierda, con signos de obstrucción bronquial, posiblemente por secreciones. Enfisema pulmonar. Ateromatosis aortocoronaria. Bocio nodular endotorácico. Dilatación de la arteria pulmonar. Bronquiectasias bilaterales.